Informe de TC de tórax
Hallazgos: Pequeña impactación mucosa en bronquio subsegmentario del segmento anterior del LSI, resto de árbol traqueobronquial permeable. Nódulo pulmonar de aproximadamente 2 mm en segmento anterior del lóbulo inferior izquierdo, estable con respecto a estudios previos. Se observa una pequeña opacidad nodular de 3 mm en el lóbulo superior izquierdo (imagen 140) que no estaba presente en estudio previo. No se observan focos de consolidación pulmonar, derrame pleural ni neumotórax. Bula subpleural en segmento anterior del LSI de aproximadamente 3,5 cm. Banda fibrosa en segmento lingular inferior, de aspecto cicatricial, inespecífica. Dilatación del arco aórtico midiendo 41mm en su eje mayor. En el interior de la vena innominada se observa imagen hipodensa intraluminal de aspecto trombótico. Corazón de tamaño normal. Ateromatosis calcificadas aorticas y en ambas coronarias. Superficie pleural y pericárdica sin alteraciones. No se observan linfonodos aumentados de tamaño. Cambios degenerativos de columna dorsal. No se observan lesiones infiltrativas en esqueleto torácico.
Impresión: Pequeña opacidad nodular en el lóbulo superior izquierdo que no estaba presente previamente. Podría corresponder a impactación mucosa. Pequeño nódulo basal izquierdo estable. Dilatación de arco aórtico, sin cambios. Imagen intraluminar sugerente de trombo en vena innominada, presente en estudio previo. Ateromatosis aorto-coronaria.